Hallazgos: Examen técnicamente adecuado, con buena opacificación de la arteria pulmonar y sus ramas. No se observan defectos de llene en el árbol arterial pulmonar compatibles con trombos. Tronco de la arteria pulmonar mide 22 mm de diámetro. Cámaras cardíacas de tamaño conservado, con relación VD VI menor a 1. Grandes vasos mediastínicos de trayecto y calibre normal. Ateromatosis cálcica de arterias coronarias y de la aorta torácica. No se observan adenopatías mediastínicas. Superficies pleurales y pericardio sin alteraciones. Árbol traqueo- bronquial principal permeable. Engrosamiento de las paredes bronquiales bilateral. No se observan focos de condensación. Nódulos de 5 y 6 mm en segmento posterior del lóbulo superior derecho (imagen 92 y 173 respectivamente) y otro de 3 mm (imagen 167). Moderado enfisema centrolobulillar y paraseptal. Esqueleto torácico sin lesiones traumáticas ni destructivas. Nódulo renal izquierdo de densidad quística, sin cambios.
Impresión: Examen sin evidencia de tromboembolismo pulmonar. Moderado enfisema pulmonar. Nódulos pulmonares derechos de naturaleza indeterminada. Ateromatosis aortocoronaria.